Descripción de hallazgos:
Árbol tráqueo-bronquial principal permeable. Grandes vasos mediastínicos de trayecto y calibre normal. Pulmones bien insuflados, sin sombras de condensación. Nódulo adosado a la cisura mayor izquierda de 8 mm, de aspecto benigno. Nódulo calcificado en el segmento superior del lóbulo inferior izquierdo, de aspecto benigno Enfisema centrolobulillar leve. No se observa derrame pleural. No se observa linfonodos mediastínicos aumentados de tamaño. Corazón de tamaño normal. Aorta con calcificaciones parietales

Impresión:
Enfisema centrolobulillar leve. Nódulos pulmonares de aspecto benigno.